Informe de TC de tórax
Hallazgos: El nódulo de mayor tamaño, lingular superior, mide 1,9 cm. de diámetro (sin cambios con respecto a TC del 25.11.09 ). Un nódulo del segmento basal lateral del lobulo inferior izquierdo mide 18 mm (sin cambios con respecto a TC del 25.11.09 y del 7.09.09). Un nódulo del segmento basal lateral del lobulo inferior izquierdo mide 16 mm (media 16 mm el 25.11.09 y 13 mm el 7.09.09. Un nódulo del segmento basal medial del lóbulo inferior derecho mide 12 mm (media 15 mm en TC del 25.11.09 y 12 mm en TC del 7.09.09). Un nódulo del segmento basal anterior del lobulo inferior derecho mide 15 mm (media 15 mm en TC del 25.11.09 y 14 mm en TC del 7.09.09). Un nódulo del segmento lateral del lobulo medio mide 12 mm (medía 13 mm en TC del 25.11.09 y 14 mm en TC del 7.09.09). Un nódulo del segmento medial del lobulo medio mide 13 mm (sin cambios con respecto a TC del 25.11.09 y del 7.09.09). Un nódulo del segmento posterior del lobulo superior derecho mide 11 mm (sin cambios con respecto a TC del 25.11.09 y del 7.09.09). Los restantes nódulos pulmonares de menor tamaño, tampoco presentan cambios significativos con respecto a controles previos No se observa aparición de otros nódulos. En el mediastino los grandes vasos tienen configuración y calibre conservado. Placas ateromatosas calcificadas aorticas. Linfonodo prevascular aumentado de tamaño, sin variación (17 mm). Catéter de quimioterapia con extremo en vena cava superior.
Impresión: Control de metástasis pulmonares sin cambios significativos con respecto a TC previa.